DESCRIPCIÓN DE HALLAZGOS: Traquea y bronquios permeables, de calibre normal. No se observan focos de condensación ni nódulos mayores de 3 mm. Superficies pleurales normales, sin derrame. Aorta torácica y arteria pulmonar de calibre conservado. Corazón de tamaño normal. No se observan adenopatías hiliares o mediastínicas. No se identifican lesiones óseas.
IMPRESIÓN: Examen sin hallazgos sugerentes de diseminación en el tórax.